Informe de TC de tórax

Hallazgos:
Árbol tráqueo-bronquial principal permeable. Nódulo sólido de aspecto neoplásico en el segmento anterior del lóbulo superior izquierdo, que mide 23 x 24 x 28mm de diámetro, de bordes espiculados, con presencia de broncograma aéreo y una pequeña cavitación central. Presenta realce heterogéneo con el medio de contraste, sin infiltración pleural evidente. Adyacente a él, se observa un pequeño nódulo de 3mm de naturaleza indeterminada. Opacidades nodulares bilaterales, centrolobulillares en vidrio esmerilado, de naturaleza inespecífica. Nódulo calcificado de aspecto benigno en el segmento ápico-posterior del lóbulo superior izquierdo. Nódulo de 3mm en el segmento superior del lóbulo inferior derecho. Nódulo de 2mm en el segmento basal lateral del lóbulo inferior derecho. Bandas atelectásicas en el lóbulo medio. Contenido de secreciones en el lumen traqueal. No se observa derrame pleural. Linfonodos calcificados en hilio izquierdo. No se observa linfonodos mediastínicos aumentados de tamaño. Grandes vasos mediastínicos de calibre normal. Cámaras cardíacas de tamaño conservado. Esqueleto óseo sin alteraciones relevantes.

Impresión diagnóstica:
Nódulo pulmonar izquierdo de aspecto neoplásico. Nódulos pulmonares pequeños bilaterales de aspecto indeterminado. Opacidades nodulares bilaterales en vidrio esmerilado, de naturaleza inespecífica.